Informe de TC de tórax

Hallazgos:
Árbol traqueobronquial principal permeable. No se observan focos de condensación. Incontables nódulos pulmonares sólidos bilaterales, de distribución aleatoria, que han aumentado significativamente en cantidad y tamaño en este control. A modo de ejemplo, los de mayor tamaño se ubican en segmento anterior del LSI (imagen 161) de 22 mm y en segmento superior del LID (imagen 180) de 21 mm y 20 mm (imagen 168), ninguno de ellos tenía representación en noviembre de 2019. Retículo subpleural en el aspecto posterior de ambos lóbulos inferiores, de mayor magnitud respecto a estudio previo. No se observa derrame pleural. Corazón de tamaño normal. Mínimo derrame pericárdico, de similar cuantía. Grandes vasos mediastínicos de calibre normal. Algunas calcificaciones parietales en la aorta y arterias coronarias. Reservorio de quimioterapia en región pectoral derecha con extremo de catéter en unión cavo-atrial. Adenopatía paracardíaca derecha de mayor tamaño, actualmente mide 12 mm en eje corto (vs 10 mm previo). Han aparecido tres adenopatía en las cadenas mamarias internas, la de mayor tamaño a derecha de 9 mm. No se han agregado lesiones óseas de aspecto agresivo en el esqueleto torácico.

Impresión:
Significativa progresión en número y tamaño de las metástasis pulmonares respecto a estudio de noviembre de 2019. Se han agregado adenopatías mamarias internas y otra paracardíaca derecha está de mayor tamaño. Ateromatosis aortocoronaria.